Descripción de hallazgos:
Arbol tráqueo-bronquial principal permeable. Engrosamiento de las paredes bronquiales, de forma difusa, de predominio hacia los bronquios segmentarios para los lóbulos inferiores, algunos de los cuales presentan impactaciones mucosas. Opacidades nodulares de disposición centrolobulillar y otras en árbol en brote, de predominio en ambos lóbulos inferiores, siendo también visibles en menor medida en el lóbulo medio y lóbulo superior izquierdo. No se observa derrame pleural. Corazón de tamaño normal. Grandes vasos mediastínicos de trayecto habitual. La aorta ascendente, dilatada, mide hasta 39 mm. El tronco de la arteria pulmonar en rango normal alto, mide hasta 29 mm. Ateromatosis cálcica del cayado aórtico, aorta descendente y arterias coronarias. Se observan linfonodos mediastínicos prominentes y adenopatías a nivel subcarinal y perihiliares a izquierda, de hasta 12 mm en su diámetro menor. No se observan lesiones óseas ni destructivas en esqueleto torácico. Hernia diafragmática posterior tipo Bochdalek con protrusión del tejido adiposo hacia la cavidad torácica de hasta 42 x 25 x 30 mm. Hernia hiatal por deslizamiento.

Impresión:
Signos inflamatorios bronquiales y de bronquiolitis infecciosa. Ateromatosis aórtica y de vasos coronarios. Hernia hiatal por deslizamiento.